TC de tórax

Antecedentes clínicos de tumor maligno del colon tratado, seguimiento. Se dispone de tomografía computada de 2017 para comparar. Hallazgos. Tráquea y bronquios de calibre normal, permeables. No se han agregado lesiones nodulares pulmonares ni áreas de condensación. Superficies pleurales lisas. Corazón de tamaño normal. Calcificaciones coronarias. Arteria pulmonar de calibre conservado. Aorta calibre normal, elongada, con placa ateroma calcificadas en las paredes. Catéter de quimioterapia subclavio izquierdo con extremo distal en vena cava superior. No se han agregado adenopatías en mediastino. No se han agregado lesiones óseas destructivas. Secuelas de fracturas costales izquierdas.

Impresión diagnóstica:
Examen sin evidencias de diseminación al tórax por su enfermedad de base.